Hallazgos: Tráquea y bronquios principales permeables. Áreas parcheadas difusas de vidrio esmerilado de predominio periférico y basal, algunas de ellas condensantes y con engrosamiento septal lo que da un patrón en “empedrado”, mayor hacia las bases. Focos de condensación subpleurales en los segmentos basales de ambos lóbulos inferiores. No se identifican nódulos sospechosos. Superficies pleurales y pericardio sin alteraciones. Corazón de tamaño normal. Grandes vasos mediastínicos de trayecto y calibre normales. Ateromatosis aórtica. No se identifican linfonodos mediastínicos mayores de milímetros. Esqueleto torácico sin lesiones de aspecto agresivo. Fractura antigua clavicular y escápular izquierda y material de osteosíntesis en húmero derecho.
Impresión diagnóstica: Hallazgos altamente sugerentes de neumonía COVID19. Ateromatosis aórtica.